Informe de TC de tórax
Hallazgos: Árbol traqueo-bronquial principal permeable. Pulmones adecuadamente insuflados, sin imágenes de condensación. Múltiples nódulos de distribución aleatoria, algunos de ellos cavitados, en ambos campos pulmonares. El de mayor tamaño a derecha mide 17 mm (imagen 209) en el segmento basal anterior, a izquierda 18 mm (imagen 180) localizado en el segmento basal anterior. Atelectasia lineal basal izquierda. Engrosamiento irregular de la cisura oblicua derecha asociado a pliegue pleural. Corazón de tamaño normal. Pericardio sin alteraciones. Grandes vasos mediastínicos de trayecto y calibre normales. Se observa adenopatías hiliares bilaterales con realce heterogéneo. Esqueleto torácico sin lesiones traumáticas ni infiltrativas evidentes.
Impresión: Nódulos pulmonares bilaterales, de mayor tamaño a lo descrito en informe previo, compatible con implantes secundarios. Adenopatías hiliares bilaterales.